TC de tórax

Descripción de hallazgos:
Examen técnicamente adecuado, con buena opacificación de la arteria pulmonar y sus ramas principales. No se observan defectos de llene en el árbol arterial pulmonar compatibles con trombos. Tronco de la arteria pulmonar de 25 mm de diámetro. Cámaras cardiacas de tamaño conservado, con relación VD/VI < 1. Calcificaciones coronarias y del plano valvular aórtico. Aorta de calibre y trayecto conservados, con ateromatosis cálcica aórtica y de vasos supra aórticos, con placas vulnerables en aorta descendente. No se observan linfonodos mediastínicos aumentados de tamaño. Pericardio sin alteraciones. Derrame pleural leve a izquierda, laminar a derecha. Árbol traqueo-bronquial principal permeable. Áreas de vidrio esmerilado de distribución parchada, de predominio en LSI y lóbulos inferiores. Atelectasias subsegmentarias bibasales. Disminución de altura de los cuerpos vertebrales T11 y L1, que pueden corresponder a fracturas por aplastamiento. Cifoescoliosis cervical y dorsal asociado a cambios degenerativos multisegmentarios. Incidentalmente se observa dilataciíon de la vía biliar intra y extrahepática. El colédoco mide hasta 17 mm, afinándose progresivamente hacia distal, sin un factor obstructivo evidente por este método.

Impresión:
Examen sin evidencias de tromboembolismo pulmonar. Vidrio esmerilado bilateral, inespecífico,puede estar en el contexto de un proceso inflamatorio-infeccioso. Derrame pleural leve a izquierda, laminar a derecha. Ateromatosis cálcica aorto-coronaria y de vasos supra aórticos, con placas vulnerables en aorta descendente.